TC de tórax

Hallazgos:
Tronco de arteria pulmonar de calibre normal. Ramas principales e intrapulmonares permeables, sin evidencia de tromboembolismo. Corazón de tamaño normal, sin dilatación de VD. Aorta torácica de calibre conservado. No observo adenopatías mediastínicas. Vía aérea central permeable. Parénquima pulmonar adecuadamente insuflado, sin imagen de infarto pulmonar. Pequeño foco de fibrosis paravertebral en lóbulo inferior derecho, posicional.

Impresión:
Examen negativo para tromboembolismo pulmonar.